INFORME DE TC DE TÓRAX
HALLAZGOS: Árbol traqueo-bronquial principal permeable. Atelectasias en segmentos basales del lóbulo inferior derecho y língula. Atelectasia de los segmentos inferiores del lóbulo inferior izquierdo, asociado al leve derrame pleural ipsilateral. Múltiples nódulos en vidrio esmerilado centrolobulillares, de 10 mm de diámetro aproximadamente, distribuidos al azar en todos los lóbulos pulmonares, algunas confluentes. No se observa focos de condensación. Nódulo sólido de 3 mm en segmento posterior del lóbulo superior derecho (92). Pericardio fino, leve cantidad líquido pericárdico. Corazón de tamaño normal. Calcificaciones de arterias coronarias y del anillo mitral. Tronco de arteria pulmonar mide 30 mm, con relación arteria pulmonar/aorta menor a 1. Extensa calcificación parietal de arco aórtico, aorta descendente y vasos supraaórticos. Drenaje anómalo de la vena pulmonar superior izquierda a vena innominada. No se observa adenopatías mediastínicas. Esqueleto torácico sin lesiones traumáticas infiltrativas evidentes. Cambios degenerativos en columna torácica.
IMPRESIÓN DIAGNÓSTICA: Múltiples nódulos en vidrio esmerilado centrolobulillares, de probable origen inflamatorio. Se sugiere controlar. Leve derrame pleural izquierdo. Atelectasias bibasales. Drenaje venoso pulmonar anómalo parcial izquierdo a vena innominada. Ateromatosis aortocoronaria.